TC de tórax

Hallazgos:
Tráquea y bronquios principales permeables. No se identifican imágenes de condensación. Pequeñas opacidades nodulares entre 2 y 5 mm bilaterales, a modo de ejemplo en lóbulo superior derecho (imágenes 53, 68, 99), en lóbulo medio (imagen 172), en lóbulo superior izquierdo (imagen 122), en língula (imagen 129) en lóbulo inferior izquierdo (imágenes 220 y 194). Pequeños granulomas calcificados, benignos. Corazón de tamaño normal. Calcificaciones en vasos coronarios. Pericardio y superficies pleurales sin alteraciones. Grandes vasos mediastínicos de calibre y trayecto normales. Placas parietales calcificadas en aorta y troncos arteriales supraaórticos. No se observan linfonodos mediastínicos mayores 10 mm. Esqueleto torácico sin lesiones de aspecto agresivo evidentes. Cambios degenerativos en columna dorsal. Fractura con signos de consolidación del 9º arco costal posterior derecho.

Impresión:
Pequeños nódulos pulmonares bilaterales de naturaleza indeterminada. Ateromatosis aortocoronaria y de vasos supraaórticos. Fractura antigua del noveno arco costal derecho.